INFORME DE TC DE TÓRAX

HALLAZGOS:
Árbol traqueo-bronquial permeable. Engrosamiento bronquial difuso. Pulmones adecuadamente insuflados. Tenues nódulos en vidrio esmerilado de distribución centrolobulillar, de predominio en ambos lóbulos superiores. Engrosamiento de septos interlobulillares en lóbulos superiores sugerente de edema. Foco de condensación atelectásica peri lobulillar en el segmento posterior del lóbulo superior derecho. Superficies pleurales y pericardio sin alteraciones. Corazón de tamaño normal. Ateromatosis aórtica y coronaria. Grandes vasos mediastínicos de calibre normales. No se observan linfonodos mediastínicos aumentados de tamaño. Esqueleto torácico sin lesiones de aspecto agresivo. espondilosis cervical y dorsal.

IMPRESIÓN:
Nódulos centrolobulillares en vidrio esmerilado y engrosamiento bronquial de probable etiología inflamatoria infecciosa. Engrosamiento de septos interlobulillares en lóbulos superiores sugerente de edema. Ateromatosis aórtica y coronaria.